Informe de TC de tórax

Hallazgos:
Tráquea y bronquios de calibre normal, permeables. No se identifican nódulos pulmonares sospechosos ni imágenes de condensación. Pequeños nódulos de morfología triangular y paracisurales en el lóbulo medio de 3 mm con el aspecto de linfonodos intrapulmonares. Superficies pleurales y pericardio sin alteraciones. Grandes vasos mediastínicos de calibre y trayecto conservados. Como variante anatómica se observa origen de arteria vertebral izquierda del cayado. Corazón de tamaño normal. No se identifican adenopatías mediastínicas ni axilares. Cambios de aspecto cicatricial en mama izquierda y región axilar ipsilateral. Pequeñas calcificaciones mamarias izquierdas. Reservorio de quimioterapia en región pectoral derecha, con extremo distal del catéter en vena cava superior. Lesión densa esternal izquierda, con densidad mayor a 1500 UH, que posiblemente corresponde a un foco de enostosis. No se identifican lesiones de aspecto infiltrativo ni destructivo evidentes en el esqueleto torácico.

Impresión:
Control de cáncer de la mama, sin imágenes sugerentes de diseminación torácica de primario conocido.